Tomografía computada de tórax
Descripción de hallazgos: Artefactos de movimiento respiratorio. Árbol traqueo-bronquial principal permeable. Actualmente no se identifica nódulo y opacidad descrita en estudio previo. Atelectasias basales subsegmentarias bilaterales, mayor a izquierda. Derrame pleural laminar bilateral. Leve engrosamiento difuso y realce del pericardio, sin derrame. Corazón de tamaño normal. Grandes vasos mediastínicos de trayecto y calibre normales. No se observan linfonodos mediastínicos aumentados de tamaño. Adenopatías axilares de hasta 16 mm de diámetro mayor, sin cambios. Esqueleto torácico sin lesiones traumáticas ni infiltrativas evidentes.
Impresión: Atelectasias basales bilaterales, lo que puede estar en contexto de una miopatía lúpica. Derrame pleural y derrame pericárdico laminar, como signos de serositis. Adenopatías axilares sin cambios.